Hallazgos:
Árbol traqueo-bronquial principal permeable. Atelectasias lineales basales derechas. Pulmones adecuadamente insuflados, sin imágenes de condensación. Nódulo de 3 mm en el lóbulo superior izquierdo (imagen 68). Superficies pleurales y pericardio sin alteraciones. Corazón de tamaño normal. Grandes vasos mediastínicos de calibre normales. Como variante anatómica la arteria carótida izquierda nace desde el tronco braquiocefálico. No se observan linfonodos mediastínicos mayores de 10 mm de diámetro menor. Esqueleto torácico sin lesiones traumáticas ni infiltrativas evidentes.

Impresión:
Pequeño nódulo pulmonar superior izquierdo inespecífico. Atelectasias basales derechas.